Hallazgos:
Examen técnicamente adecuado, con opacificación apropiada de la arteria pulmonar y sus ramas. No se observan imágenes de trombo en la circulación arterial pulmonar. Tronco de la arteria pulmonar dilatado mide 41 mm de diámetro. Cámaras cardiacas de tamaño conservado, con relación VD/VI < 1. Mínimo derrame pericárdico residual. Los focos de condensación bilaterales con distorisión de la arquitectura pulmonar no muestran cambios significativos, salvo una discreta mayor retacción del foco de condensación del LID. Neumotórax izquierdo laminar, sin cambios. Imagen sugerente de hematoma de la pared torácica derecha, de menor volumen. Aorta permeable y de calibre normal. Catéteres de inserción periférica derecho e izquierdo con extremo distal en vena cava superior. Cánula de traqueostomía con extremo distal a 22 mm de la carina. Se mantienen las secreciones traqueales bajo el nivel de la cánula y bronquios fuentes, no oclusivas, mayores a derecha. Tubo de drenaje en espacio pleural izquierdo a nivel del tercer espacio intercostal.

Impresión:
Examen sin evidencias de tromboembolismo pulmonar. Control de neumonía multifocal bilateral con persistencia de focos de condensación, a excepción del LID que presenta retracción parcial. Distorsión de la arquitectura pulmonar Neumotórax izquierdo laminar, sin cambios. Dilatación del tronco de la arteria pulmonar. Imagen sugerente de hematoma de la pared torácica derecha, de menor volumen.